Tomografía computada de tórax
Hallazgos: Artefacto de movimiento respiratorio. Vía aérea principal permeable. Pulmones hipoinsuflados. Foco de condensación parcial en la periferia del lóbulo inferior derecho. Algunas opacidades periféricas de relleno alveolar en el lóbulo inferior izquierdo. Banda atelectásica en el lóbulo superior derecho. Engrosamiento septal y del intersticio axial pulmonar bilateral, más acentuado a derecha. No se observa derrame pleural ni neumotórax. Aorta torácica permeable y de calibre conservado. Tronco de la arteria pulmonar mide aproximadamente 23 mm; la rama pulmonar derecha mide 16 mm y la izquierda 8 mm. Aumento de tamaño de las cavidades cardiacas derechas. Aumento de calibre de las venas pulmonares derechas, las cuales confluyen en una única estructura vascular que drena en la aurícula izquierda. Las venas pulmonares izquierdas son pequeñas y también drenan en la aurícula izquierda. No se observa derrame pericárdico. Aumento de densidad del tejido adiposo mediastínico y dilatación de arterias bronquiales, especialmente izquierda. Linfonodos mediastínicos e hiliares de tamaño normal. Pequeña hernia hiatal por deslizamiento. Alambres de cerclaje esternales, con fractura de la tercera asa. Esqueleto torácico sin alteraciones. Solución de continuidad y enfisema de las partes blandas del epigastrio.
Impresión diagnóstica: Foco de condensación basal derecho y opacidades alveolares del lóbulo inferior izquierdo, que pudieran corresponder a focos de contusión pulmonar. Signos de edema intersticial pulmonar bilateral, mayor a izquierda. Cardiomegalia, con dilatación de cavidades derechas. Signos de cardiopatía congénita operada, aparentemente drenaje venoso pulmonar anómalo. Asimetría de tamaño de los vasos pulmonares, con menor tamaño a izquierda. /addendum 23-Dec-13 Addendum creado por [NOMBRE] Addendum: Donde dice: Engrosamiento septal y del intersticio axial pulmonar bilateral, mas acentuado a derecha, debe decir engrosamiento septal y del intersticio axial pulmonar bilateral, mas acentuado a izquierda. Avisado a [NOMBRE], EU servicio de Intermedio Quirúrgico.